Informe de TC de tórax
Descripción de hallazgos: Árbol traqueo-bronquial principal permeable. Leve enfisema paraseptal, con una pequeña bula aislada en el lóbulo inferior derecho, mide 12 mm. Pequeña opacidad parenquimatosa, en el segmento basal anterior del lóbulo inferior izquierdo, de aspecto residual (sin cambios significativos con respecto a examen previo).. No se observan focos de condensación ni nódulos pulmonares de aspecto sospechoso. Superficies pleurales y pericardio sin alteraciones. Corazón de tamaño normal. Grandes vasos mediastínicos de calibre conservados, tortuosidad de la aorta descendente. Tenues placas de ateroma parcialmente calcificadas en aorta, en el origen de los vasos supraaórticos y coronarias Catéter central yugular derecho con extremo distal en aurícula derecha No se observa linfonodos mediastínicos aumentados de tamaño. Esqueleto torácico sin lesiones traumáticas ni infiltrativas. Leve espondilosis dorso-lumbar.
Impresión: Leve enfisema pulmonar Leve ateromatosis aorto-coronaria